Informe de TC de tórax
Hallazgos: Examen técnicamente adecuado, con buena opacificación de la arteria pulmonar y sus ramas. No se observan defectos de llene en el árbol arterial pulmonar compatibles con trombos. Tronco de la arteria pulmonar de 26 mm de diámetro. Corazón de tamaño aumentado a expensas del ventrículo izquierdo, cual presenta una imagen lineal hipodensa que compromete el subendocardio, compatible con un infarto. Se identifica además un defecto de llene de 22 mm en la pared ventricular izquierda, compatible con un trombo. Severo derrame pericárdico con un espesor máximo de 37 mm. Grandes vasos mediastínicos de calibre y trayecto conservado. Placas de ateroma calcificado en arco aórtico y arterias coronarias. Linfonodos mediastínicos aumentados de tamaño paratraqueales inferiores bilaterales, subcarinales y subaórtico de hasta 17 mm. Algunos de ellos con calcificaciones. Árbol traqueo-bronquial principal permeable. Engrosamiento bronquial. Engrosamiento del intersticio axial bilateral. Enfisema centrolobulillar y paraseptal en ambos lóbulos superiores. Tres focos de relleno alveolar heterogéneos, de base pleural en los segmentos basales bilaterales. Foco de relleno alveolar en el segmento anterior del LSD. Nódulos centrolobulillares bilaterales en lóbulos superiores, medio y língula. Área focal de vidrio esmerilado en el segmento apico posterior del lóbulo superior izquierdo. No se observa derrame pleural. Aneurisma parcialemnte trombosado de aorta abdominal infrarrenal que compromete desde el segmento inmediatamente caudal a la emergencia de las arterias renales extendiéndose a la arteria iliáca común derecha. Mide 49 mm. Sin signos de rotura inminente. Esqueleto torácico sin lesiones traumáticas ni infiltrativas evidentes.
Impresión: Severo derrame pericárdico. Cardiomegalia con secuela isquémica del ventrículo izquierdo y trombo intracavitario. Focos de condensación en el lóbulo superior izquierdo, asociado a un área focal de vidrio esmerilado y nódulos cenbtrolobulillares que puede ser de origen inflamatorio- infeccioso. Focos de relleno alveolar heterogéneos bibasales que pueden ser de origen inflamatorio o corresponder a infartos pulmonares. Signos de edema pulmonar Enfisema pulmonar. Adenopatías mediastinicas. Ateromatosis aorto-coronaria. Aneurisma parcialmente trombosado de aorta abdominal infrarrenal. Sin signos de rotura inminente.